Informe de TC de tórax
Hallazgos: Se logra adecuado contraste a nivel de arteria pulmonar y ramas segmentarias. Trombo en la arteria del lóbulo inferior izquierdo previo a su división en las ramas basales, el que se extiende hacia los segmentos basal anteromedial, lateral y posterior. No se observan otros defectos de llene. Arteria pulmonar a nivel de la bifurcación de calibre normal. Cámaras cardiacas de tamaño normal, sin desviación de septo y con relación VD/VI menor a 1. Árbol tráqueo-bronquial principal permeable. Grandes vasos mediastínicos de calibre normal, con placas ateromatosas calcificadas en arco aórtico, troncos supraórticas y aorta descendente. Condensacion en forma de cuña y rodeada de vidrio esmerilado a nivel basal izquierdo. Leve derrame pleural a izquierda y laminar a derecha. Adenopatías cervicales bajas, subcarinales y paraesofágicas de hasta 14mm.
Impresión diagnóstica: Tromboembolismo pulmonar a nivel de la arteria del lóbulo inferior izquierdo, el que se extiende a las ramas segmentarias basales izquierdas, sin signos de sobrecarga ventricular ni hipertensión pulmonar. Infarto-hemorragia basal izquierda. Leve derrame pleural a izquierda y laminar a derecha. Adenopatías mediastínicas y cervicales bajas.